Tomografía computada de tórax

Hallazgos:
Examen técnicamente adecuado, con buena opacificación de la arteria pulmonar y sus ramas. No se observan defectos de llene en el árbol arterial pulmonar compatibles con trombos. Tronco de la arteria pulmonar de 27 mm de diámetro. Cámaras cardiacas de tamaño conservado, con relación VD/VI < 1. Grandes vasos mediastínicos sin alteraciones. No se observan linfonodos mediastínicos aumentados de tamaño. Ya no se observa la pequeña imagen nodular de 3 mm en el origen del bronquio fuente derecho. Pulmones hipoinsuflados. Leve derrame pleural bilateral mayor a derecha. Leve menor derrame pleural izquierdo en comparación con examen previo. Condensación y atelectasia parcial de los lóbulos inferiores sin cambios significativos. Nódulo pulmonares de 3 mm en el segmento anterior del LID y en el segmento lingular. Esqueleto torácico sin lesiones.

Impresión diagnóstica:
Examen sin evidencias de tromboembolismo pulmonar. Derrame pleural bilateral de leve menor cuantía a izquierda y estable a derecha, asociado a focos de condensación bibasales. Nódulos pulmonares de naturaleza indeterminada.